INFORME DE TC DE TÓRAX

HALLAZGOS:
Árbol traqueo-bronquial principal permeable. Pulmones adecuadamente insuflados, sin imágenes de condensación. Nódulos de hasta de 3 mm en LSD (imágenes 73 y 105), en segmento superior del LID (imagen 162), segmento anterior del LSI (imagen 76); sin cambios. No han aparecido nuevos nódulos. Superficies pleurales y pericardio sin alteraciones. Corazón de tamaño normal. Grandes vasos mediastínicos de trayecto y calibre normales. Tenues calcificaciones parietales en el cayado aórtico. No se observan linfonodos mediastínicos aumentados de tamaño. Esqueleto torácico sin lesiones traumáticas ni destructivas. Cambios degenerativos en columna, con disminución de altura de los cuerpos vertebrales dorsales medios y aumento de la cifosis.

IMPRESIÓN:
Pequeños nódulos pulmonares indeterminados, estables. Tenue ateromatosis aórtica.